Tomografía computada de tórax

Antecedentes clínicos:
Shock séptico.

Hallazgos:
Tubo traqueal bien situado. Leve derrame pleural bilateral. Condensación y atelectasia en ambos lóbulos inferiores en los segmentos basales. Defectos de llene en el territorio vascular pulmonar principalmente los lóbulos inferiores, particularmente a derecha, compatible con trombos. El tronco de arteria pulmonar aumentada de calibre, mide 33 mm. Corazón aumentado tamaño a expensas del VI. La relación VD - VI es menor de 1. No se observan adenopatías hiliares o mediastínicas. Linfonodos cervicales inferiores y axilares normales. Glándula tiroides aumentada de tamaño. Vía venosa en tronco braquiocefálico izquierdo. Estructura ósea sin lesiones destructivas o infiltrativas.

Impresión diagnóstica:
Hallazgos compatibles con tromboembolismo pulmonar. Aumento de calibre del tronco de la arteria pulmonar. Atelectasia y condensación basal bilateral, posiblemente relacionada al TEP. Leve derrame pleural bilateral. Cardiomegalia.